TOMOGRAFÍA COMPUTADA DE TÓRAX

DESCRIPCIÓN DE HALLAZGOS:
Vía aérea principal permeable, secreciones traqueales y en bronquios principales. Leve engrosamiento difuso de las paredes bronquiales y dilatación bronquial cilíndrica en los segmentos basales de los lóbulos inferiores y lóbulo medio. No se observa focos de condensación ni nódulos de carácter sospechoso. Pequeño nódulo sólido redondo de 4 mm adyacente a la cisura menor, inespecífico. Dilatación de aorta ascendente, mide 44 mm, el arco transverso y la aorta descendente también están algo dilatados y tortuosos, la aorta descendente proximal, mide 38 mm y la supradiafragmática mide 33 mm. Calcificaciones parietales aórticas y en troncos supraaórticos. Opacidad pulmonar focal en banda en el segmento basal posterior del lóbulo inferior izquierdo, adyacente a la aorta descendente tortuosa, puede reflejar cambios fibróticos focales. No se observan adenopatías. Corazón de tamaño normal, sin derrame pericárdico, con calcificaciones coronarias. Sin lesiones óseas de carácter agresivo.

IMPRESIÓN DIAGNÓSTICA:
Dilatación de aorta ascendente. Ateromatosis aortocoronaria. Escasas bronquiectasias bibasales.